TC de tórax
Hallazgos: Tráquea y bronquios centrales permeables. Aorta y arteria pulmonar de calibre normal. No se demostró adenopatías mediastínicas, hiliares ni supra claviculares. Corazón y los grandes vasos son de características normales en este estudio no contrastado. Hay un aumento de tamaño difuso de la glándula tiroides con componente intra torácico.
Impresión: Bocio parcialmente intra torácico. Ateromatosis aorto coronaria.